TOMOGRAFÍA COMPUTADA DE TÓRAX
DESCRIPCIÓN DE HALLAZGOS: Árbol traqueo-bronquial principal permeable. Pulmones adecuadamente insuflados, sin imágenes de condensación. Nódulos yuxtacisurales, el mayor de 5 mm en el aspecto anterior de la cisura menor derecha (imagen 113, serie 4) y otro más pequeño de 3 mm adyacente a segmento basal lateral derecho (imagen 165, serie 4), con aspecto de linfonodos. Superficies pleurales y pericardio sin alteraciones. Corazón de tamaño normal. Arteria carótida interna izquierda nace de tronco arterial común, como variante normal. Grandes vasos mediastínicos de trayecto y calibre normales. No se observa linfonodos mediastínicos aumentados de tamaño. Adenopatías axilares bilaterales, la mayor a izquierda de 13 mm. Esqueleto torácico sin lesiones. Imagen nodular hiperdensa de 13 mm en el espesor del tejido mamario izquierdo, inespecífica.
IMPRESIÓN: Pequeñas adenopatías axilares bilaterales, mayor a izquierda. Nódulos pulmonares derechos, con aspecto de linfonodos.